INFORME DE TC DE TÓRAX
DESCRIPCIÓN DE HALLAZGOS: Examen limitado por artefacto de movimiento respiratorio. Se ha instalado catéter de hemodiálisis izquierdo con extremo distal en auricula derecha. Cateteres de inserción periférica y yugular derechos con extremo distal en vena cava superior. Tubo endotraqueal a 12 mm de la carina. Tráquea y bronquios principales permeables. Se ha instalado tubo de drenaje multipropósito derecho con extremo distal del espacio pleural lateral del lóbulo inferior. Significativa disminución de derrame pleural derecho, actualmente leve, con re expansión parcial de la atelectasia del lóbulo inferior. Atelectasia parcial del lóbulo medio sin cambios. Aumento del derrame pleural izquierdo, aun de cuantía moderada, sin signos de loculación. Atelectasia completa del lóbulo inferior izquierdo y parcial de la língula. Han aparecido opacidades pulmonares en vidrio esmerilado peribroncovasculares, con pequeños focos de condensación y engrosamiento septal difuso liso. Corazón de tamaño normal. Grandes vasos mediastínicos de calibre normal. Placas de ateroma calcificadas parietales aórticas. Ha aparecido adenopatía paratraqueal derecha baja de 11 mm y algunos linfonodos hiliares derechos y subaórtico de hasta 10 mm. Sonda enteral avanzada a abdomen. Sin lesiones óseas de aspecto agresivo. Signos de edema de las partes blandas de la pared torácica y abdominal.
IMPRESIÓN DIAGNÓSTICA: Disminución de derrame pleural derecho. Derrame pleural izquierdo moderado, de mayor cuantía. Adenopatía paratraqueal inferior derecha. Signos de edema pulmonar. Ateromatosis aórtica. Tubo traqueal en posición baja.